Informe de TC de tórax

Hallazgos:
La colección pleural derecha está loculada, organizada y rellena completamente de líquido. Ocupa mayor volumen que en el examen anterior, que se estima en 40-45% del volumen del hemitórax. El pulmón derecho está disminuido pasivamente de volumen secundario a la colección pleural. A izquierda el neumotórax ha disminuido y se observa mejor expansión pulmonar. No hay derrame a este lado, sólo engrosamiento pleural secundario a pleurodesis. Quistes pulmonares bilaterales en lóbulos superiores y lóbulo medio sin cambios. No se observan focos de condensación. Grandes vasos mediastínicos de trayecto y calibre normal. No se observa linfonodos mediastínicos aumentados de tamaño. Corazón de tamaño normal.